Informe de TC de tórax
Hallazgos: Vía aérea principal permeable. Bronquiectasias cilíndricas del lóbulo medio, sin cambios. Remisión significativa del foco de condensación del lóbulo inferior derecho, persistiendo una banda densa atelectásica paravertebral. Atelectásicas subsegmentarias de lóbulo medio. Enfisema centrilobulillar y paraseptal bilateral en ambos lóbulos superiores y de menor cuantía en segmentos superiores de lóbulos inferiores, sin cambios. Adenopatías hiliar derecha impresiona de menor tamaño, mide 11 mm. Resto sin cambios.
Impresión: Focos de condensación en el lóbulo inferior derecho, en resolución. Enfisema pulmonar moderado. Adenopatías hiliares y mediastínicas que impresionan reactivas.